INFORME DE TC DE TÓRAX

HALLAZGOS:
Examen técnicamente adecuado, con buena opacificación de la arteria pulmonar y sus ramas. Se observa un defecto de llene central en la arteria para el segmento basal posterior derecho con extensión a una de sus ramas, asociado a foco de condensación del mismo segmento, de forma cuneiforme y base pleural con presencia de broncograma aéreo.y circundado parcialmente por opacidades en vidrio esmerilado Banda atelectásicas en los segmentos anterior y apicoposterior del LSI, del segmento anterior del LSD y basal posterior del LID. Nódulo pulmonar sólido de 7 mm, con bordes irregulares, en el segmento basal medial del LII. Tronco de la arteria pulmonar de 23 mm de diámetro. Cámaras cardiacas de tamaño conservado, con relación VD/VI < 1. Grandes vasos mediastínicos sin alteraciones. No se observan linfonodos mediastínicos aumentados de tamaño. Pericardio sin alteraciones. Árbol traqueo-bronquial principal permeable. Esqueleto torácico sin lesiones. En los cortes de abdomen se observa el hígado de forma y tamaño conservado, con disminución difusa de su densidad.

IMPRESIÓN:
Hallazgos compatibles con tromboembolismo pulmonar de aspecto reciente que compromete la arteria para segmento pulmonar basal posterior izquierdo y ramas, con foco de condensación del mismo segmento, sugerente de infarto pulmonar. Esteatosis hepática difusa. Nódulo pulmonar en el segmento basal medial del LII, de naturaleza indeterminada, que se sugiere controlar.